TC de tórax

Hallazgos:
Tráquea y bronquios principales permeables. Impactaciones mucosas traqueales y en ambos bronquios principales que se movilizan post tos. En el lóbulo superior derecho se identifican pequeños focos de consolidación lobulillares marginados por vidrio esmerilado. Opacidades en vidrio en la ambas bases pulmonares y leve retículo, mayores a derecha, que se acompañan de imágenes de enfisema. No se observan nódulos sólidos pulmonares mayores de 4 mm. Moderado enfisema centrolobulillar y paraseptal mayor en lóbulos superiores. Superficie pleural y pericárdica sin alteraciones relevantes. Corazón de tamaño normal. Leve dilatación de la raíz aortica, mide 42 mm. Resto de los vasos mediastinicos de trayecto y calibre normales. Ateromatosis aortica y de vasos supra aórticos calcificada. No se identifican linfondos mediastinicos ni hiliares mayores de 10 mm. Espondilosis dorsal. No se identifican lesiones óseas infiltrativas.

Impresión:
No se observan hallazgos sugerentes de diseminación en el tórax Pequeños focos de condensación y vidrio esmerilado en el LSD, de aspecto inflamatorio-infeccioso. Enfisema pulmonar, Leve reticulado y vidrio esmerilado bibasal inespecífico. Leve dilatación de la raíz aórtica.